Tomografía computada de tórax

Hallazgos:
Árbol traqueo-bronquial principal permeable. Divertículo traqueal posterolateral derecho. No se observa imágenes de condensación. Nódulo pulmonar en vidrio esmerilado de 5 mm ubicado en segmento apical del lóbulo superior derecho (imagen 76). No observo otros nódulos. Trazas de enfisema pulmonar centrolobulillar. Superficies pleurales y pericardio sin alteraciones. Grandes vasos mediastínicos de calibre conservado. Calcificaciones parietales aórticas. No se observa adenopatías mediastínicas, hiliares ni axilares. Esqueleto torácico sin lesiones traumáticas ni infiltrativas evidentes. Espondilosis dorsal. Nódulo tiroideo de 7 mm de diámetro, ubicado en lóbulo derecho.

Impresión diagnóstica:
Nódulo tiroideo derecho. Ateromatosis aórtica.